TOMOGRAFÍA COMPUTADA DE TÓRAX

HALLAZGOS:
El examen muestra ambas venas subclavias permeables, continuas, así como adecuada permeabilidad de las venas yugulares internas, confluencia y troncos venosos. El tronco venoso braquiocefálico derecho se observa comprimido, filiforme, adyacente al tronco venoso y arteria innominada derecha se observa aumento de volumen mal delimitado que impresiona como un hematoma mediastínicos sin signos de sangrado activo, y se asocia a cambios inflamatorios de tejido adiposo adyacente y mínima desviación traqueal. La aorta torácica presenta ateroma caracterizado placas calcificadas, existe esclerosis cálcica de la válvula aórtica. Acentuada calcificación de arterias coronarias. Troncos arteriales supraaórticos permeables, sin evidencia de disección. Vía aérea central permeable. Parénquima pulmonar poco insuflado, atelectasia subsegmentaria bibasal.

IMPRESIÓN DIAGNÓSTICA:
Hematoma mediastínico adyacente a vasos innominados a derecha, sin signos de sangrado activo. Ateromatosis aórtica y coronaria, esclerosis cálcica de la válvula aórtica.